Tomografía computada de tórax
Hallazgos: Árbol traqueo-bronquial principal permeable. Pulmones sin imágenes de condensación. Algunos pequeños nódulos sólidos pulmonares, uno de 4 mm en el segmento apicoposterior del LSI (Imagen 89) , sin cambios y dos de 3 mm (Imagen 201) y de 2 mm (Imagen 225) en los segmentos basales lateral y posterior del LII, respectivamente, no presentes en examen previo. Bandas atelectásicas en la língula. Corazón de tamaño normal. Pericardio sin alteraciones. Tenues calcificaciones coronarias. Grandes vasos mediastínicos permeables. Ateromatosis marginal de la aorta torácica. No se observa linfonodos mediastínicos aumentados de tamaño. Foco esclerótico en segundo arco costal derecho, inespecífico, sin cambios. Clips metálicos proyectados adyacentes al esófago distal y a la unión gastroesofágica.
Impresión: Pequeños nódulos pulmonares izquierdos, el del lóbulo superior sin cambios y los del lóbulo inferior no presentes en estudio previo.